Antecedentes clínicos:
Metástasis hepáticas. Quiste anexial. Obs tromboembolismo pulmonar.

Descripción de hallazgos:
Examen limitado por artefactos de movimiento. La circulación pulmonar es evaluable hasta el nivel segmentario. No se observan defectos de llene que sugieran tromboembolismo. El tronco de la arteria pulmonar aumentada de calibre, mide 32 mm. Corazón aumentado de tamaño a expensas del VI. La relación VD - VI es menor de 1. Electrodos marcapasos en aurícula derecha y VD. Aorta torácica de trayecto y calibre conservado con placas de ateroma parietales. Calcificaciones en arterias coronarias. Tráquea y bronquios permeables. Nódulos pulmonares bilaterales, el mayor de ellos de 6 mm ubicado en el lóbulo superior izquierdo (imagen 53). Leve derrame pleural bilateral y atelectasia pasiva de lóbulos inferiores. No se observan linfonodos mediastínicos o hiliares aumentadas de tamaño. Tiroides con nódulos en su espesor parcialmente definidos. No se observan evidentes lesiones óseas.

Impresión:
Examen sin hallazgos sugerentes de tromboembolismo pulmonar. Cardiomegalia. Aumento de calibre del tronco de la arteria pulmonar. Derrame pleural bilateral leve. Nódulos pulmonares bilaterales, que pueden corresponder a implantes secundarios. Aterosclerosis aórtica y coronaria.